Descripción de hallazgos:
Árbol tráqueo-bronquial principal permeable. Grandes vasos mediastínicos de trayecto y calibre normal. Pulmones regularmente insuflados. Focos de condensación en lóbulo medio y ambos lóbulos inferiores. Nodulo calcificado de 3,5mm en el lóbulo medio. No se observa derrame pleural. No se observa linfonodos mediastínicos aumentados de tamaño. Linfonodos subcarinales calcificados. Corazón de tamaño normal.

Impresión diagnóstica:
Focos de condensación en lóbulo medio e inferiores, que podrían corresponder a neumonia multifocal.